Informe de TC de tórax

Hallazgos:
Vía aérea principal permeable. Engrosamiento bronquial y algunas bronquiectasias cilíndricas en el lóbulo inferior izquierdo, con tapones mucosos hipodensos. No se observa focos de condensación ni nódulos sospechosos. Pequeño nódulo de 2 mm periférico en la língula (imagen 157), inespecífico. Disminución difusa de la densidad del parénquima del lóbulo inferior izquierdo, con menor número estructuras vasculares. Superficie pleural lisa, sin derrame. Disminución de calibre de la vena yugular interna derecha, que pueden traducir secuelas de trombosis. Restantes vasos del mediastino de calibre normal. Corazón de tamaño conservado. Calcificaciones en el anillo mitral y en el plano valvular aórtico. No se observa derrame pericárdico. Linfonodos mediastínicos de tamaño normal. Glándula tiroides heterogénea. Nódulo hiperdenso de 8 mm en el cuerpo vertebral T8, que puede corresponder a foco de enostosis. Otros pequeños nódulos similares en la cabeza humeral derecha. No se observa lesiones óseas de tipo agresivo.

Impresión diagnóstica:
Sin evidencias de diseminación secundaria. Bronquiectasias y signos de bronquiolitis constrictiva del lóbulo inferior izquierdo.